Informe de TC de tórax
Hallazgos: Tráquea y bronquios permeables, de calibre normal. Parénquima pulmonar sin focos de condensación ni nódulos sospechosos. Opacidad nodular de aspecto benigno en la base derecha. No se observa derrame pleural. Grandes vasos del mediastino de trayecto y calibre normal. Corazón de tamaño normal. No se observan linfonodos hiliares o mediastínicos aumentados de tamaño. No se identifican lesiones óseas.
Impresión: Examen sin hallazgos sugerentes de diseminación de su enfermedad en el tórax.